Descripción de hallazgos: Tráquea y árbol bronquial principal permeable. Se mantienen estables los nódulos de 7mm en el segmento basal lateral del lóbulo inferior izquierdo (imagen 189) y en el segmento apical del lóbulo superior derecho (imagen 58). No han aparecido nuevos nódulos de aspecto sospechoso. No se observan focos de condensación. Superficies pleurales y pericardio sin alteraciones. Corazón de tamaño normal. Grandes vasos mediastínicos de trayecto y calibre normales. El tronco de la arteria pulmonar mide 24 mm. Ateromatosis calcificada del arco aórtico y algunas calcificaciones en vasos coronarios. Linfonodos mediastínicos de tamaño conservado. Esófago no dilatado. Esqueleto torácico sin lesiones agresivas. Cambios degenerativos de la columna dorsal. Pared torácica sin alteraciones Lesiones focales hepáticas hipodensas posiblemente quísticas y calcificaciones en el segmento VII, sin cambios. Calcificaciones en la glándula suprarrenal derecha.
Impresión: Estabilidad de los nódulos pulmonares respecto a estudios previos desde 2013, lo cual sugiere benignidad. Ateromatosis aortocoronaria.